TC de tórax
Hallazgos: Árbol traqueobronquial principal permeable. No se observa imagen de condensación. Nódulos sólidos de 4 mm en el segmento anterior de lóbulo superior derecho (imagen 119), de 3 mm en el segmento lateral del lóbulo medio (191), de 4 mm en el segmento basal posterior del lóbulo inferior derecho (211), de 3 mm en el segmento basal posterior del lóbulo inferior derecho (imagen 242) Y de 4 mm en el segmento basal anteromedial del lóbulo inferior izquierdo (233). Superficies pleurales y pericárdica sin alteraciones. Grandes vasos mediastínicos de calibre trayecto normales. Corazón de tamaño normal. No se observa linfonodos mediastínicos ni hiliares aumentados de tamaño. Aumento de tamaño del lóbulo tiroideo izquierdo y nódulos hipodensos bilaterales, el mayor posterior izquierdo de 23 mm. No se observa lesiones óseas traumáticas ni destructivas. Dos calcificaciones de 4 y 6 mm en la glándula mamaria derecha.
Impresión: Pequeños nódulos pulmonares bilaterales, de naturaleza indeterminada. Bocio nodular.